Tomografía computada de tórax
Hallazgos: Árbol traqueo-bronquial principal permeable. Múltiples focos de relleno alveolar de mayor tamaño en el segmento posterior del lóbulo inferior izquierdo, uno de menor tamaño en similar ubicación a derecha y otros pequeños bilaterales de distribución periférica de predominio en lóbulos superiores. Asocian imágenes de vidrio esmerilado. No se observa derrame pleural ni pericárdico Corazón de tamaño normal. Grandes vasos mediastínicos de trayecto y calibre normales. No se observan linfonodos mediastínicos aumentados de tamaño. Esqueleto torácico sin lesiones. Espondilosis dorsal Quistes hepáticos de 5 y 4 mm a derecha e izquierda respectivamente. Quiste renal de aspecto simple bilaterales de los de mayor tamaño de 11 cm a izquierda y 3,5 cm a derecha
Impresión diagnóstica: Múltiples focos de condensación pulmonar bilaterales de predominio periférico. Quistes hepáticos y quistes renales de aspecto simple según lo descrito.